TC DE TÓRAX

DESCRIPCIÓN DE HALLAZGOS:
Adecuada opacificación de la arteria pulmonar y sus ramas. No se observan defectos de llenado luminal de las arterias pulmonares hasta las ramas segmentarias. Arteria pulmonar de calibre normal (25 mm.). Silueta cardiaca aumentada de tamaño. Relación ventrículo derecho/ventrículo izquierdo menor a 1. Derrame pericardico laminar. Signos de edema del intersticio axial peribroncovascular en ambos hilios. Grandes vasos mediastínicos de trayecto y calibre normal. Árbol tráqueo-bronquial principal permeable. Pulmones regularmente insuflados, con focos de atenuación en vidrio esmerilado de distribución peribroncovascular en ambos lobulos superiores, incluyendo el segmento lingular y segmento superior del lobulo inferior derecho . Extenso derrame pleural, con componente cisural, de predominio derecho. Atelectasia pasiva de segmentos basales bilaterales. Enfisema paraseptal escaso. No se observa linfonodos mediastínicos aumentados de tamaño.

IMPRESIÓN:
Sin evidencia de tromboembolismo pulmonar. Opacidades de en vidrio esmerilado multifocales, compatibles con proceso infeccioso. Derrrame pleural bilateral de moderada cuantía y signos de edema del intersticio axial, lo que puede guardar relación con congestion secundaria a falla cardiaca.